Tomografía computada de tórax
Hallazgos: Vía aérea principal permeable. Numerosos nódulos centrolobulillares en ambos lóbulos superiores, algunos con distribución en árbol en brote. No se observa focos de condensación. No hay evidencias de derrame pleural ni neumotórax. Engrosamientos pleurales nodulares bilaterales, a izquierda con calcificaciones. Corazón de tamaño normal. Pericardio sin alteraciones. Grandes vasos del mediastino de calibre dentro de rangos normales. Calcificaciones coronarias. Linfonodos mediastínicos de tamaño normal. Aumento de volumen y densidad de las partes blandas paraesternales derechas y retroesternales, con leve enfisema de partes blandas asociado en estas últimas. Lesiones de aspecto quístico hepáticas y parapiélicas bilaterales. Adenomas suprarrenales bilaterales de hasta 13 mm. Minimo neumotorax y neumomediastino izquierdo. lesion espontaneamente densa en musculo pectoral izquierda de 3 cm .
Impresión: Minimo neumotorax y neumomediastino izquierdo. lesion espontaneamente densa pectoral izquierda sugerente de hematoma. Compromiso inflamatorio infeccioso de la vía aérea pequeña biapical. Signos de enfermedad pleural relacionada al asbesto. Ateromatosis coronaria.